Tomografía computada de tórax

Hallazgos:
Neutropenia febril, se cuenta con tomografía del 6 de noviembre. Hallazgos. Vía aérea principal permeable. No se observa focos de condensación ni nódulos pulmonares, tampoco derrame pleural. Grandes vasos mediastínicos de calibre normal. Catéter central izquierdo con extremo distal en vena cava superior. Corazón de tamaño normal. Mínima cantidad líquido pericárdico, menor que en tomografía previa. No se observaron adenopatías. Sin lesiones óseas de carácter infiltrativo. Bocio nodular.